Hallazgos: Moderado enfisema centrolobulillar y paraseptal mayor en los lóbulos superiores. Bronquiectasias cilíndricas y varicosas en el segmento anterior del lóbulo superior derecho. Superficies pleurales normales. Traqueocele derecho. Grandes vasos de calibre conservado. Placas calcificadas en la pared aórtica. Corazón de tamaño normal. Linfonodos mediastínicos sin alteraciones.
Impresión diagnóstica: Moderado enfisema pulmonar. Bronquiectasias en el lóbulo superior derecho. Ateroesclerosis aórtica.